TC de tórax

Hallazgos:
Árbol traqueo-bronquial principal permeable. Secreción mucosa en tráquea. Pulmones sin imágenes de condensación ni nódulos sospechosos. Superficies pleurales y pericardio sin alteraciones. Corazón de tamaño normal. Placas ateromatosas parcialmente calcificadas en aorta, troncos supraaórticos, coronaria izquierda. Calcificaciones en el plano valvular aórtico. Grandes vasos mediastínicos de trayecto y calibre normales. No se observan linfonodos mediastínicos aumentados de tamaño. Esqueleto torácico sin lesiones traumáticas ni destructivas. Reservorio de quimioterapia en pared torácica derecha con catéter con extremo distal en vena cava superior.

Impresión:
Examen sin evidencias de diseminación intratorácica de primario conocido.